Hallazgos:
Árbol tráqueo-bronquial principal permeable. Grandes vasos mediastínicos de trayecto y calibre normal. Pulmones bien insuflados, sin imágenes de condensación. Aumento de la densidad de aspecto reticular en ambas lóbulo inferiores, que desaparecen en la posición prono, sugerente de fenómenos hipoventilatorios. Pequeño nódulo pulmonar en segmento anterior del LSI, de 3 mm. No se observa derrame pleural. No se observa linfonodos mediastínicos aumentados de tamaño. Aumento de tamaño del corazón.

Impresión:
Pequeño nódulo pulmonar de naturaleza indeterminada. Cardiomegalia.